ANTECEDENTES:
Control de nódulos pulmonares.

DESCRIPCIÓN DE HALLAZGOS:
Vía aérea permeable. Los nódulos pulmonares subsólidos no presentan cambios al comparar con estudio anterior, el mayor de ellos ubicado en el lóbulo medio, mide 7 mm. No se observan focos de condensación. No se observa derrame pleural. Aorta torácica y arteria pulmonar de calibre conservado. Arteria subclavia derecha aberrante como variante. Corazón de tamaño normal. Linfonodos hiliares y mediastínicos sin alteraciones. Estructura ósea sin lesiones destructivas o infiltrativas.

IMPRESIÓN DIAGNÓSTICA:
Nódulos pulmonares sin variaciones.